Informe de TC de tórax
Hallazgos: Examen técnicamente adecuado, con buena opacificación de la arteria pulmonar y sus ramas. No se observan defectos de llene en el árbol arterial pulmonar compatibles con trombos. Tronco de la arteria pulmonar de 23 mm de diámetro. Cámaras cardiacas de tamaño conservado, con relación VD/VI < 1. Grandes vasos mediastínicos sin alteraciones. Se ha instalado un catéter venoso yugular izquierdo con extremo distal en vena cava superior. Imagen densa, adyacente al trayecto de la vena yugular interna derecha, en su cara medial, mide hasta 13 x 28 mm a nivel de la tiroides, desplazándola hacia medial, puede corresponder a un hematoma. La masa mediastínica de partes blandas paratraqueal derecha, se observa de similar tamaño, compromiendo y desplazando las estructuras adyacentes, actualmente no observándose permeabilidad del bronquio fuente derecho, con aparente mayor compromiso del lumen traqueal el que se encuentra parcialmente ocupado por componente de partes blandas. Atelectasia completa del pulmón derecho, asociado a mayor ascenso diafragmático ipsilateral. Progresión del derrame pleural derecho, el que actualmente alcanza el vértice torácico, sin signos sugerentes de loculación. Las múltiples adenopatías mediastínicas paratraqueales superiores, retrotraqueales, no muestran variaciones significativas. A nivel cervical inferior derecho, se observa una imagen densa, presente ya en estudio previo, que impresiona de similar tamaño, ya no apreciándose las burbujas aéreas en su interior y que puede corresponder a un conglomerado de adenopatías o a extensión del hematoma previamente descrito. Resto del examen no muestra cambios significativos que consignar.
Impresión: Examen sin hallazgos sugerentes de tromboembolismo pulmonar. Atelectasia completa del pulmón derecho de origen posiblemente mixto, asociado a masa mediastínica paratraqueal derecha posiblemente neoplásica con las características descritas, y a progresión del derrame pleural ipsilateral. Adenopatías mediastínicas derechas y cervicales inferiores ipsilaterales sin cambios significativos. Pequeño hematoma cervical derecho.